Descripción de hallazgos: Examen limitado por artefacto de movimiento respiratorio. La evaluación del árbol arterial pulmonar es adecuada, con buena opacificación de la arteria pulmonar y sus ramas. Defecto de llene central en la rama arterial del segmento medial del lóbulo medio, compatible con tromboembolismo pulmonar. Tronco de la arteria pulmonar de 19 mm de diámetro. Cámaras cardiacas de tamaño conservado, con relación VD/VI < 1. Calcificaciones del anillo valvular mitral. Moderado-severo derrame pericárdico, con un espesor máximo de 19 mm. Ateromatosis cálcica aórtica, coronaria y de troncos supraaórticos. Adenopatías mediastínicas subcarinales, paratraqueales inferiores derechas e hiliares bilaterales de hasta 13 mm. Moderado derrame pleural bilateral, mayor a derecha, asociado a atelectasias pasivas segmentarias basales bilaterales. Nódulo sólido de 29 mm en el segmento basal anterior del LII, de contornos espiculados, que realza tras la administración de medio de contraste. Nódulo sólido de 5 mm en el lóbulo medio, marginado por un halo de vidrio esmerilado. Focos de relleno alveolar basales izquierdos. Árbol traqueo-bronquial principal permeable. Tubo endotraqueal con extremo distal a 28 mm de la carina. Bocio multinodular, destacando un nódulo de mayor tamaño a derecha de 18 mm. Esqueleto torácico sin lesiones traumáticas ni infiltrativas evidentes.
Impresión diagnóstica: Nódulo pulmonar sólido basal derecho de aspecto neoplásico. Nódulo pulmonar en lóbulo medio, indeterminado. Tromboembolismo pulmonar segmentario del lóbulo medio, de aspecto agudo, sin signos de sobrecarga ventricular derecha. Focos de relleno alveolar basales izquierdos. Adenopatías mediastínicas e hiliares bilaterales. Moderado derrame pleural bilateral, mayor a derecha. Moderado-severo derrame pericárdico. Ateromatosis aórtica, coronaria y de troncos supraaórticos. Bocio difuso multinodular.